Tomografía computada de tórax

Descripción de hallazgos:
Nódulos pulmonares estables. Resto del estudio sin variaciones significativas.